Tomografía computada de tórax
Descripción de hallazgos: Vía aérea principal permeable. No se observan imágenes de condensación. Numerosos nódulos pulmonares bilaterales, algunos calcificados. En particular se observa aumento de tamaño del nódulo sólido ubicado en el segmento basal anterior del lóbulo inferior derecho (imagen 96) , el que mide actualmente 10 mm (previamente 8 mm), asociado a la aparición de dos nuevos nódulos de hasta 5 mm en contacto con el previo (imagen 94). El resto de los nódulos no presenta cambios significativos respecto a examen previo. Moderado enfisema pulmonar, de predominio centrolobulillar y apical. No se observa derrame pleural. Corazón de tamaño normal. Calcificaciones coronarias. Pericardio sin alteraciones. Tronco de la arteria pulmonar aumentado de calibre, hasta 34 mm, sin cambios. Ateromatosis cálcica aórtica y de vasos supra aórticos. Dilatación sacular del arco aórtico, sin cambios. No se observa linfonodos mediastínicos aumentados de tamaño. Pequeña hernia diafragmática posterior derecha, con contenido adiposo, sin cambios. Cambios degenerativos de la columna dorsal. Esqueleto torácico sin lesiones destructivas.
Impresión: Nódulos pulmonares bilaterales. Aumento de tamaño de nódulo en lóbulo inferior derecho asociado a la aparición de dos nuevos nódulos adyacentes. Moderado enfisema pulmonar, sin cambios. Aumento de calibre del tronco de la arteria pulmonar. Ateromatosis aorto-coronaria y de vasos supra-aórticos.